Tomografía computada de tórax

Hallazgos:
Árbol traqueo-bronquial principal permeable. Tubo endotraqueal con extremo distal a 40 mm de la carina. Leve neumotórax bilateral, mayor a derecha. Algunos focos de relleno alveolar peribroncovascular en el lóbulo superior e inferior del pulmón derecho. Atelectasia de los segmentos basales de ambos lóbulos inferiores mayor a derecha. Bandas atelectasicas bilaterales. Corazón de tamaño normal. Aumento de diámetro del tronco de la arteria pulmonar hasta 39 mm. No se observan linfonodos mediastínicos aumentados de tamaño. Fracturas desplazadas de los arcos costales anteriores de la segunda a la octava costilla derecha, fractura del arco costal posterior de la primera, novena, décima y duodécima costilla derecha. Fractura del aspecto posterior del primer y octavo arco costal izquierdo. Fractura del cuerpo de la escápula derecha. Moderado enfisema subcutáneo enl hemitórax derecho. Se identifican dos tubos de drenaje, el derecho con extremo distal en el apex y el izquierdo con extremo distal a nivel subhiliar. Cateter venoso centra subclavio derecho, con extremo distal en aurícula derecha.

Impresión:
Leve neumotórax bilateral, mayor a derecha.. Focos de relleno alveolar, inepecíficos, considerar contusión. Atelectasias bilaterales. Fracturas costales bilaterales según lo descrito. Fractura de escápula derecha. Aumento del diámetro de la arteria pulmonar.